TC de tórax

Antecedentes clínicos:
Hemoptisis en estudio.

Descripción de hallazgos:
Tráquea y bronquios permeables. Enfisema pulmonar centrolobulillar. Extensos focos de condensación ni inclusión central en el lóbulo superior derecho, lóbulo medio y lóbulo inferior derecho, asociado a aumento atenuación en vidrio esmerilado adyacente. En el pulmón izquierdo se observan escasos focos de vidrio esmerilado peribronquiales también distribución central. Derrame pleural bilateral leve, mayor derecha. A derecha con componente intracisural. Aorta torácica y arteria pulmonar y calibre normales. Corazón de tamaño límite normal superior. Calcificaciones en arterias coronarias y en la válvula aórtica. Linfonodos mediastínicos leve aumentados de tamaño levemente aumentados de tamaño. Nódulo tiroideo derecho.

Impresión:
Extensas opacidades de relleno alveolar de predominio derecha, que pueden corresponder a neumonía. En el diagnóstico diferencial podría mencionarse un edema pulmonar asimétrico o una hemorragia alveolar unilateral, ambas presentaciones poco frecuentes. Derrame pleural bilateral mayor derecha. Enfisema pulmonar. Aterosclerosis aórtica y coronaria.